Tomografía computada de tórax

Descripción de hallazgos:
Tráquea y bronquios principales permeables. Pequeñas imágenes nodulares sub pleurales en el lóbulo medio, de aspecto inespecífica. Derrame pleural laminar bilateral. No observo masas pulmonares. No observo adenopatías, la aorta torácica presenta calcificación parietal moderada. La arteria pulmonar de calibre normal. Corazón de tamaño normal. Múltiples lesiones líticas vertebrales costales en el esternón y ambas escápulas, destacando dos ellas con gran componente de partes blandas en la región medial de la escápula derecha de 3 cm, y arco costal antero inferior izquierdo, también de 3 cm. No observo adenopatías supra claviculares ni axilares.

Impresión diagnóstica:
Sin evidencias de lesión primaria intra torácica. Pequeños nódulos indeterminados del lóbulo medio. Múltiples imágenes de sustitución óseas y mínimo derrame pleural bilateral.